TOMOGRAFÍA COMPUTADA DE TÓRAX

DESCRIPCIÓN DE HALLAZGOS:
Artefacto por movimiento respiratorio, especialmente en las bases pulmonares, que degrada la calidad del examen. Vía aérea principal permeable. Impactaciones mucosas en la vía aérea periférica. No se observa focos de condensación ni infiltrados pulmonares que sugieran hemorragia alveolar. No se identifica nódulos pulmonares sospechosos. No se observa derrame pleural. Superficies pleurales lisas. Grandes vasos del mediastino de calibre conservado. Calcificaciones parietales aórticas y en troncos supraaórticos. El tronco de la arteria pulmonar mide 29 mm. Corazón de tamaño normal. No se observa derrame pericárdico. Linfonodos mediastínicos de tamaño normal. No se observa adenopatías hiliares. Esqueleto torácico sin lesiones infiltrativas.

IMPRESIÓN:
Ateromatosis aórtica y de troncos supraaórticos.